TC de tórax
Descripción de hallazgos: Vía aérea principal permeable. Secreciones en el lumen de la tráquea. Persiste nódulo sólido de 13 mm lingular (imagen 282), con calcificación central, sin cambios respecto a estudio previo. No se observa focos de condensación ni aparición de nuevos nódulos. Imágenes aisladas enfisema paraseptal. Superficies pleurales y pericardio sin alteraciones. Corazón de tamaño normal. Grandes vasos mediastínicos de calibre y trayecto normales. Escasas placas de ateroma parietales en aorta descendente. No se observa linfonodos mediastínicos mayores a 10 mm. Esqueleto sin lesiones óseas destructivas. Pequeña hernia de Bochdalek izquierda con contenido adiposo, sin cambios.
Impresión: Nódulo pulmonar izquierdo sin cambios significativos con respecto a estudio previo. Ateromatosis aórtica.